TOMOGRAFÍA COMPUTADA DE TÓRAX
DESCRIPCIÓN DE HALLAZGOS: Árbol traqueo-bronquial principal permeable. No se observan focos de condensación ni nódulos sospechosos. Superficies pleurales y pericardio sin alteraciones. Aorta torácica de y arteria pulmonar de calibre normales. No se observan imágenes de trombos en la circulación pulmonar. Las cavidades cardíacas izquierdas son prominentes. No se observan linfonodos mediastínicos mayores a 10 mm. Esqueleto torácico sin lesiones destructivas.
IMPRESIÓN DIAGNÓSTICA: Examen sin hallazgos patológicos definidos.